TC DE TÓRAX
HALLAZGOS: Se obtiene contraste adecuado de arteria pulmonar y sus ramas. No se identifican defectos de llene sugerentes de trombo. Tronco de la arteria pulmonar discretamente dilatado. Cardiomegalia leve. Discreto crecimiento de cámaras cardíacas derechas. Abundantes calcificaciones en territorio de arterias coronarias, particularmente en arteria DA. Aorta de calibre normal. Calcificaciones en el arco y aorta descendente. No se observa derrame pericárdico. Derrame pleural bilateral leve. Signos sugerentes de edema del intersticio axial . Condensación periférica en segmentos basales del lóbulo derecho, posiblemente por atelectasia pasiva Enfisema pulmonar paraseptal y centrolobulillar.
IMPRESIÓN: Sin evidencias de tromboembolia pulmonar. Enfisema pulmonar. Signos de edema del intersticio axial ¿ cardiogénico ? Cardiomegalia. Ateromatosis cálcica aórtica y coronaria. Derrame pleural bilateral leve.